Tomografía computada de tórax
Descripción de hallazgos: Árbol traqueo-bronquial principal permeable. Pulmones sin imágenes de condensación ni nódulos sospechosos. Atelectasias subsegmentarias lingular y basal izquierda. Superficies pleurales y pericardio sin alteraciones. Corazón de tamaño normal. Grandes vasos mediastínicos de trayecto y calibre normales. No se observa linfonodos mediastínicos aumentados de tamaño. Esqueleto torácico sin lesiones. Gran hernia hiatal con ascenso del estómago a cavidad torácica, sin signos de complicación.
Impresión: Voluminosa hernia hiatal con ascenso del estómago a cavidad torácica.